TC de tórax
Hallazgos: Vía aérea principal permeable. No se observa focos de condensación. Nódulos pulmonares bilaterales en número mayor a 10, especialmente en los lóbulos inferiores, de distribución al azar, el mayor ubicado en el segmento basal anteromedial del lóbulo inferior izquierdo de 4 mm. No se observa derrame pleural. Grandes vasos mediastínicos de calibre conservado. Corazón de tamaño normal. Calcificaciones parietales aórticas. Linfonodos mediastínicos de tamaño normal. Esqueleto torácico sin lesiones destructivas.
Impresión: Nódulos pulmonares bilaterales sugerentes de implante secundarios.